TOMOGRAFÍA COMPUTADA DE TÓRAX

DESCRIPCIÓN DE HALLAZGOS:
Examen limitado por artefactos de movimiento. Presencia de secreciones traqueales. Pulmones hipoinsuflados, con numerosos focos de condensación bilaterales, el de mayor tamaño en el lóbulo superior izquierdo. Bandas atelectásicas en el lóbulo inferior derecho. Leve derrame pleural bilateral, mayor a izquierda. No se observa linfonodos mediastínicos aumentados de tamaño. Grandes vasos mediastínicos de trayecto normal. La aorta ascendente mide 38 mm, la descendente mide 29 mm y el tronco de la arteria pulmonar mide 39 mm. Corazón de tamaño normal.

IMPRESIÓN:
Compatible con neumonia multifocal. Leve derrame pleural bilateral, mayor a izquierda. Aumento de calibre de tronco de la arteria pulmonar.